TC de tórax

Descripción de hallazgos:
Árbol traqueobronquial principal permeable. Persiste una lesión osteolítica en el arco posterolateral de la séptima costilla derecha, con compromiso de los arcos costales contiguos que demuestra un aumento del componente de partes blandas que se extiende al plano muscular de la pared adyacente. Medía 27 mm de grosor y actualmente mide 36 mm. Esta zona tiene una densidad de 60 UH que no varían con el uso de contraste endovenoso. La fibrosis post actínica en el parénquima pulmonar adyacente a la lesión descrita no presentan cambios significativos. Nódulo retrocrural derecho, que ha disminuido de tamaño, siendo de 18 x 13 mm (previo 31 x 18 mm) Nódulos paravertebrales derechos de menor tamaño que en estudio previo, midiendo actualmente el mayor de ellos 23 x 9 mm (antes 27 x 12 mm) Pulmones adecuadamente insuflados, sin focos de condensación ni nódulos pulmonares. Se han acentuado las opacidades reticulares de predominio subpleural, especialmente en el tercio medio y superior pulmonar izquierdo. Residuos pleuroparenquimatosos discretos en ápices pulmonares, mayores a derecha. Leve derrame pleural derecho sin cambios significativos. Corazón de tamaño normal. Grandes vasos mediastínicos de trayecto y calibre conservados, el tronco de la arteria pulmonar mide 23 mm. Ateromatosis aórtica. No se observan linfonodos mediastínicos aumentados de tamaño. Fracturas de la 5ª a 9ª costilla derecha, sin cambios. Cambios degenerativos de la columna dorsal. En las porciones visibles del abdomen se observan quistes renales bilaterales, sin mayores cambios.

Impresión:
Lesión lítica costal derecha que demuestra un aumento del grosor que se extiende a la pared torácica y que no muestra captación significativa del contraste. Este aparente crecimiento puede corresponder solo a una colección hemática. Podría ser útil evaluar con una ecotomografía. Disminución de tamaño de los nódulos paravertebrales derechos y nódulo retrocrural. Leve derrame pleural derecho. Signos de enfermedad pulmonar intersticial, con progresión de opacidades reticulares hacia tercio medio y superior. Fracturas antiguas costales derechas.